Tomografía computada de tórax

Descripción de hallazgos:
Tráquea y bronquios permeables. Leve dilatación bronquial cilíndrica basales. No se observan focos de condensación Opacidad nodular subsólida de 5 mm en el lóbulo medio. Mínimo reticulado y vidrio esmerilado subpleural de predominio basal. No se observa derrame pleural. Aorta torácica de trayecto y calibre conservado. Placas de ateroma en la pared aórtica. Tronco de la arteria pulmonar de calibre normal, mide 29 mm. Corazón de tamaño normal. No se observan adenopatías hiliares o mediastínicas. Linfonodos cervicales inferiores y axilares normales. Estructura ósea sin lesiones destructivas o infiltrativas.

Impresión:
Mínimo reticulado y vidrio esmerilado inespecífico, que podría corresponder a una manifestación inicial de una enfermedad intersticial. Pequeñas bronquiectasias cilíndricas basales.